Tomografía computada de tórax

Hallazgos:
Árbol traqueo-bronquial principal permeable. No se observan focos de condensación ni nódulos sospechosos. Atelectasias subsegmentarias bibasales, predominantemente en segmentos basal medial, basal posterior y superior del lóbulo inferior derecho, y lingular. No se observa derrame pleural, pericárdico ni neumotórax. Corazón de tamaño normal. Placas de ateromas calcificadas en arterias coronarias y aorta. Grandes vasos mediastínicos de calibre conservado. No se observan adenopatías mediastínicas. En el esqueleto torácico no se observan lesiones óseas destructivas. Cambio degenerativos dorsales. Pequeña hernia hiatal por deslizamiento. Pequeña calcificación en cuadrante interno de la mama izquierda, de 2 mm.

Impresión:
Ateromatosis aórtica y de vasos coronarios. Pequeña hernia hiatal por deslizamiento. Pequeña calcificación de la mama izquierda. De estimarse necesario se sugiere estudiar de forma diferida.